Descripción de hallazgos:
Árbol traqueobronquial principal permeable. Resolución parcial del foco de condensación del lóbulo superior derecho respecto a control de octubre de 2020, corresponde casi exclusivamente a vidrio esmerilado pero han reaparecido algunas áreas de condensación. Las opacidades subpleurales y peribroncovasculares en vidrio esmerilado de los lóbulos inferiores vistas también en octubre, actualmente corresponden a focos de condensación perilobulillares, con similar distribución. No se observa bronquiectasias por tracción ni panal. Superficies pleurales sin alteraciones. No se observa derrame. Corazón de tamaño normal, sin derrame pericárdico. Grandes vasos mediastínicos de calibre trayecto normal. El tronco de arteria pulmonar mide 26 mm. Se mantiene el defecto de llenado subsegmentario basal posterior del lóbulo inferior derecho. No se observan linfonodos mediastínicos aumentados de tamaño. Leve dilatación esofágica. No se observan lesiones óseas de aspecto agresivo. Prótesis mamarias.

Impresión:
Condensaciones multifocales, por su morfología y comportamiento son compatibles con neumonía organizada. Tromboembolismo pulmonar subsegmentario basal posterior derecho.